Informe de TC de tórax
Hallazgos: Examen limitado por artefacto de movimiento respiratorio. Árbol tráqueo-bronquial principal permeable. Pulmones hipoinsuflados. Pequeños nódulos mal definidos en vidrio esmerilado y algunas áreas de árbol en brote, de distribución peribroncovascular y periférica en língula, LM y segmento anterior del LSD. No se observas imágenes de condensación. Atelectasias subsegmentarias bibasales. Superficies pleurales y pericardio sin alteraciones. Corazón de tamaño normal. Grandes vasos mediastínicos de calibre y trayecto conservados. Linfonodo de 11 mm en la región prevascular. Esqueleto torácico sin lesiones traumáticas ni destructivas evidentes.
Impresión: Opacidades pulmonares multifocales de aspecto inflamatorio- infeccioso. Adenopatía mediastínica.